DESCRIPCIÓN DE HALLAZGOS:
Catéter venoso central con extremo distal en aurícula derecha y otro en vena cava superior. Árbol tráqueo-bronquial principal permeable. Grandes vasos mediastínicos de trayecto y calibre normal. Pulmones hipoinsuflados. Pequeños focos de aumento de densidad en vidrio esmerilado en el lóbulo superior derecho con leve engrosamiento bronquial y escasas opacidades centrolobulilllares en el segmento posterior. Bandas atelectásicas en el lóbulo inferior derecho. Leve derrame pleural izquierdo. No se observa linfonodos mediastínicos aumentados de tamaño. Linfonodo calcificado en arco aórtico. Linfonodos axilares derechos aumentados de tamaño. Corazón de tamaño normal. Ascenso del hemidiafragma derecho. Masa suprarrenal izquierda, compatible con mielolipoma, descrita en exámen previo.

IMPRESIÓN:
Las opacidades del LSD son inespecíficas, puede corresponder a focos inflamatorios. Leve derrame pleural izquierdo. Aumento del tamaño de linfonodos axilares derechos de aspecto inespecífico. Mielolipoma suprarrenal izquierdo.